TC DE TÓRAX
HALLAZGOS: Traquea y bronquios permeables y de calibre normal. Pequeño nódulo de 3 mm. en el segmento apical del lóbulo superior derecho. No se observan focos de condensación. Banda atelectásica basal derecha. Superficies pleurales normales. La aorta ascendente mide 35 mm. y la descendente 28 mm. La arteria pulmonar principal mide 32 mm. Placas de ateroma calcificadas en aorta y arterias coronarias. Corazón de tamaño normal. Linfonodos mediastínicos sin alteración. En la base del hemitórax derecho se observa una formación nodular de 4 x 2,2 cm. de baja densidad, estructura homogénea y pared fina, que puede corresponder a un quiste pericárdico.
IMPRESIÓN: Pequeño nódulo pulmonar derecho de naturaleza indeterminada. Aumento de calibre de la arteria pulmonar. Ateromatosis aórtica y de arterias coronarias. Quiste pericárdico.